TC de tórax

Hallazgos:
Árbol tráqueo-bronquial principal permeable. Engrosamiento de paredes bronquiales. Bonquiectasias en lóbulos superiores y lóbulo medio EN los lóbulos superiores asociado a disminución de volumen y cambios cicatriciales. Atelectasia del lóbulo inferior izquierdo de aspecto cicatricial con bronquiectasias en su espesor Patrón en mosaico de atenuación del parénquima, bilateral sin cambios significativos respecto a examen del 09/07/2012. Opacidades de relleno alveolar periféricas en lóbulo medio presentes en estudio anterior ha aumentado y se han agregado otra opacidades parenquimatosas de relleno alveolar en el pulmón izquierda y el lóbulo inferior derecho. No se observa derrame pleural. No se observa linfonodos mediastínicos aumentados de tamaño. Dilatación de cavidades cardiacas derechas. Tronco de arteria pulmonar dilatado mide 47 mm de diámetro. Aorta con calcificaciones parietales.

Impresión:
Focos de relleno alveolar bilateral compatibles con compromiso infeccioso. Bronquiectasias de lóbulos superiores y lóbulo medio. Atelectasia del lóbulo inferior izquierdo de aspecto cicatricial. Patrón en mosaico sugerente de bronquiolitis constrictiva, sin cambios respecto a examen previo. Signos de hipertension pulmonar severa.